Tomografía computada de tórax
Hallazgos: Arteria pulmonar permeable, de calibre normal, mide 23 mm a nivel del tronco, adecuadamente contrastada. Defecto de llene hipodenso central en la arteria del segmento posterior del lóbulo superior derecho. Aorta de calibre normal. Corazón de tamaño normal, No se observa derrame pericardico. Linfonodos mediastínicos e hiliares de hasta 10 mm, algunos de ellos calcificados. Traquea y bronquios principales permeables. Pulmones bien insuflados, no se observan focos de condensación ni masas pulmonares. No se observa derrame pleural. Pequeña calcificacionm redondeada de 4 mm en lóbulo superior derecho
Impresión: Signos de tromboembolismo pulmonar en segmento posterior del lóbulo superior derecho, sin signos de hipertensión pulmonar ni sobrecarga ventricular derecha.